Tomografía computada de tórax

Hallazgos:
Árbol traqueo-bronquial principal permeable. No se observa focos de condensación ni nódulos. Escasas opacidades reticulares subpleurales en lóbulo medio y lóbulo inferior derecho, con aisladas bronquiolectasias por tracción. No se observa panal. Superficies pleurales y pericardio sin alteraciones. Corazón de tamaño normal. Grandes vasos mediastínicos de trayecto y calibre normales. Placas ateromatosas calcificadas en arco aórtico, aorta descendente, origen de vasos supraaórticos y arterias coronarias. Engrosamiento parietal difuso del esófago torácico, concéntrico en el tercio superior y asimétrico en la unión del tercio medio con el tercio inferior, con obstrucción de calibre del lumen a este nivel, con adenopatías paraesofágicas derechas y subcarinales de hasta 15 mm. Esqueleto torácico sin lesiones infiltrativas evidentes. Fractura no desplazada del séptimo arco costal anterior derecho, con signos de consolidación en evolución y muy pequeño rasgo de fractura del sexto arco costal anterior derecho.

Impresión:
Engrosamiento parietal del esófago torácico, concordante con el diagnóstico de referencia, asociado a adenopatías mediastínicas. Ateromatosis aorto-coronaria. Incipientes cambios fibróticos pulmonares bibasales. Fractura costal derecha.